TC de tórax

Descripción de hallazgos:
Árbol traqueo-bronquial principal permeable. Pulmones adecuadamente insuflados, sin imágenes de condensación. Pequeños nódulos pulmonares bilaterales de distribución aleatoria, sólidos, que varían entre 1 y 4 mm (al menos 20).Pequeño nódulo subsólido en el segmento apical del lóbulo superior derecho de 3 mm (imagen 103). Superficies pleurales y pericardio sin alteraciones. Corazón de tamaño normal. Grandes vasos mediastínicos de trayecto y calibre normales. No se observa linfonodos mediastínicos aumentados de tamaño. Foco esclerótico en el cuerpo vertebral de T6, compatible con foco de enostosis. No se observan lesiones óseas destructivas. Dos nódulos sólidos en mama derecha de 11 mm y otro a izquierda de contorno lobulado de 18 mm. Gas y cambios postquirúrgicos en partes blandas de la región cervical anterior. Disminución difusa de la densidad hepática, compatible con esteatosis. El hígado presenta varias imágenes focales hipodensas no caracterizables en este estudio no contrastado, la mayor de 12 mm en el segmento VIII.

Impresión:
Nódulos pulmonares bilaterales, sugerentes de implantes secundarios. Nódulos mamarios bilaterales, de naturaleza indeterminada. Esteatosis hepática. Lesiones focales hepáticas que se sugiere estudiar dirigidamente.